Informe de TC de tórax

Hallazgos:
Tráquea y bronquios fuentes permeables. En el segmento medial del lóbulo medio se observa una masa sólida con broncograma aéreo, de márgenes parcialmente definidos, que mide aproximadamente 41 x 34 mm en sus diámetros mayores, que contacta la pleura mediastínica. Dicha masa produce amputación de la arteria y bronquio para este segemnto. Otra masa sólida parcialmente delimitada de aproximadamente 36 x 26 mm se encuentra en el segmento superior del lóbulo inferior derecho, también en contacto con la pleura adyacente. Engrosamiento septal liso y del intersticio peribroncovascular pulmonar derecho. Numerosos nódulos sólidos de distribución al azar pulmonares bilaterales, los mayores de 12 mm, algunos de ellos con broncograma aéreo. Leve engrosamiento pleural difuso a derecha con derrame pleural laminar. No se observa derrame pleural izquierdo. Enfisema pulmonar centrolobulillar y paraseptal. Grandes vasos mediastínicos de trayecto y calibre conservados. Corazón globalmente aumentado de tamaño. Linfonodo paratraqueal derecho de 11 mm, subcarinal de 12 mm e hiliar izquierdo de 10 mm y numerosos linfonodos en el resto del mediastino menores de 10 mm. Imagen quística renal derecha de 23 mm.

Impresión:
Masas pulmonares derechas de aspecto neoplásico, con signos de linfangitis carcinomatosa derecha, asociado a engrosamiento pleural y derrame laminar. Adenopatías mediastínicas e hiliares izquierdas. Nódulos pulmonares bilaterales compatibles con implantes secundarios. Enfisema pulmonar.